TC de tórax

Hallazgos:
Vía aérea principal permeable. No se observa imágenes de condensación. Nódulo subpleural sólido en el segmento superior del lóbulo inferior izquierdo de 6 mm, sin variaciones de tamaño. No se observa derrame pleural. Grandes vasos mediastínicos de trayecto y calibre normales. Corazón de tamaño normal. No se observa linfonodos mediastínicos aumentados de tamaño.

Impresión:
Nódulo subpleural derecho estable en tamaño, posiblemente corresponda a linfonodo.